HALLAZGOS: Aorta torácica de calibre y trayecto conservados en todos sus segmentos. Como variante anatómica se observa origen común del tronco braquiocefálico y la carótida común izquierda. Tronco de la arteria pulmonar de 22 mm de diámetro. No se observan defectos de llene en la circulación pulmonar que sugieran trombos. Corazón de tamaño normal. Pericardio sin alteraciones. No se observa derrame pleural. Atelectasias subsegmentarias bibasales posteriores. Linfonodos mediastínicos de tamaño normal. Árbol traqueo-bronquial principal permeable. No se identifican focos de condensación ni nódulos sospechosos. Esófago normal. Esqueleto torácico sin lesiones infiltrativas. Nódulo tiroideo derecho calcificado de 6 mm.
IMPRESIÓN: Examen sin evidencia de enfermedad aórtica aguda. Nódulo tiroideo.